Tomografía computada de tórax

Hallazgos:
Vía aérea principal permeable. No se observa focos de condensación. Leve engrosamiento septal. Imagen quística en el segmento basal posterior del lóbulo inferior izquierdo, de 7 mm, de aspecto enfisematoso. No hay cambios en el nódulo sólido de 5 mm de la língula. No se observa nódulos sospechosos. No se observa derrame pleural ni neumotórax. Corazón de tamaño normal. No se observa derrame pericárdico. El tejido tímico descrito en el mediastino anterior en examen previo ha desaparecido. Grandes vasos mediastínicos sin alteraciones. Hernia hiatal paraesofágica con ascenso de fondo gástrico y parte del cuerpo gástrico del tórax. Tiroides aumentada de tamaño. Esqueleto torácico sin alteraciones significativas. Imagen nodular sólida de 11 mm adyacente al segmento hepático VI, bien delimitada, que no ha variado de tamaño respecto a examen previo, inespecífica. Leve dilatación de vía biliar intra y extrahepática.

Impresión:
Desaparición del tejido tímico mediastínico. Nódulo pulmonar lingular, sin cambios. Hernia hiatal.